Informe de TC de tórax
Descripción de hallazgos: Árbol tráqueo-bronquial principal permeable. Opacidades en vidrio esmerilado parcheadas de distribución peribroncovascular en regiones basales y periférico subpleural en lóbulos superiores de predominio en pulmón derecho, asociado a bronquiolo ectasias por tracción. No se observa derrame pleural. No se observa linfonodos mediastínicos aumentados de tamaño. Corazón con cavidades cardiacas prominentes. El tronco de la arteria pulmonar mide 23 mm (normal)
Impresión: Las alteraciones visualizadas en el parénquima pulmonar son compatibles con enfermedad pulmonar difusa que puede corresponder a un COP o NSIP.